Tomografía computada de tórax

Descripción de hallazgos:
Examen técnicamente adecuado, con buena opacificación de la arteria pulmonar y sus ramas. No se observa defectos de llene en las ramas de la arteria pulmonar compatibles con trombos. Tronco de la arteria pulmonar mide 23 mm. Corazón de tamaño conservado, con relación VD/VI < 1. Restantes vasos mediastínicos de trayecto y calibre normal. Ateromatosis aórtica. Superficies plurales y pericardio sin alteraciones. Árbol traqueo-bronquial principal permeable. Pulmones bien insuflados, sin imágenes de condensación ni nódulos sospechosos. No se observa lesiones óseas traumáticas ni destructivas.

Impresión:
Examen sin evidencia de tromboembolismo pulmonar. Ateromatosis aórtica.